Informe de TC de tórax

Descripción de hallazgos:
Arbol tráqueo bronquial principal permeable, evidenciándose leve cantidad de secreciones a nivel del bronquio fuente derecho. Engrosamiento de paredes bronquiales bilateralmente. No se evidencia focos de condensación pulmonar. Opacidades lineales en la base pulmonar izquierda y segmento lingular inferior, que puede ser cicatricial o atelectásico subsegmentario. En el segmento apical del lóbulo superior derecho se evidencia un pequeño nódulo de 2 mm. No se evidencia signos de derrame pleural ni neumotórax. Grandes vasos mediastínicos de calibre y trayecto conservado. Se observan múltiples placas de ateroma calcificado a nivel de arteria braquiocefálica y aorta, como también a nivel de arterias coronarias. Calcificaciones en anillo valvular y velos aórticos. Calcificación del anillo valvular mitral. Corazón de tamaño conservado. A nivel pre-traqueal se evidencia una adenopatía de 15 mm. de diámetro menor, aislada.

Impresión:
Pequeño nódulo pulmonar en el lóbulo superior derecho de aspecto indeterminado. Adenopatía mediastínica pre-traqueal aislada, posiblemente reactiva. Ateromatosis cálcica aórtica y de arterias coronarias. Calcificaciones en válvula aórtica y anillo mitral.